Tomografía computada de tórax
Antecedentes clínicos: Cáncer de colon IV. Se compara con examen de julio de 2018.
Hallazgos: Vía aérea principal permeable. No se observa focos de condensación. Pequeño nódulo peribronquiolar de 3 mm en el segmento basal lateral del lóbulo inferior derecho, sin cambios. Han aparecido algunas opacidades centrolobulillares peribronquiolares en el segmento basal posterior del lóbulo inferior izquierdo. No se observa derrame pleural. Grandes vasos mediastínicos permeables y de calibre normal. Corazón de tamaño normal, no se observa derrame pericárdico. No se observa adenopatías. Reservorio de quimioterapia subcutáneo pectoral derecho, con extremo distal de catéter en vena cava superior. No se observa lesiones óseas destructivas.
Impresión: Pequeño nódulo pulmonar basal derecho, sin cambios. Opacidades centrolobulillares de reciente aparición en el lóbulo inferior izquierdo, que pueden ser de origen inflamatorio.